TC de tórax
Hallazgos: Árbol traqueo-bronquial principal permeable. Bandas apicales cicatriciales bilaterales, que determinan bronquiectasias por tracción y disminución de volumen , mayor a derecha. En la periferia del segmento superior del LII se observa un grupo de densidades centrolobulillares, posiblemente por impactación mucosa o compromiso inflamatorio de vía aérea pequeña. No se observan nódulos sospechosos. Superficies pleurales y pericardio sin alteraciones. Corazón de tamaño normal. Grandes vasos mediastínicos de trayecto y calibre normales. No se observan linfonodos mediastínicos aumentados de tamaño. Esqueleto torácico sin lesiones traumáticas ni infiltrativas evidentes. Esófago dilatado con contenido líquido que determina nivel hidroaéreo.
Impresión: Lesiones de aspecto cicatricial en ambos lóbulos superiores. No se observa imagen de diseminación intratorácica de su enfermedad de base.